Informe de TC de tórax

Descripción de hallazgos:
Árbol traqueo-bronquial principal permeable. Pulmones sin imagen de condensación. Lóbulo de la vena acigos, como variante anatómica. No se observan nódulos sospechosos. Superficies pleurales y pericardio sin alteraciones. Corazón de tamaño normal. Grandes vasos mediastínicos son de calibre y trayecto conservados. Catéter venoso central con reservorio en pared torácica izquierda con extremo distal en tronco venoso braquiocefálico izquierdo. No se observan linfonodos mediastínicos aumentados de tamaño. No se observan lesiones destructivas en esqueleto torácico.

Impresión diagnóstica:
Examen sin hallazgos de diseminación de su patología de base.